Tomografía computada de tórax

Hallazgos:
Tráquea y bronquios principales permeables, con leve engrosamiento bronquial difuso. Diminución de calibre el bronquio principal izquierdo y oclusión del bronquio para lóbulo inferior izquierdo. Masa de aspecto neoplásico, redondeada, en el lóbulo inferior izquierdo, mal delimitada, que mide aproximadamente 115 x 82 x 108 mm, invade y ocluye el bronquio para lóbulo inferior izquierdo, la arteria lobar inferior izquierda y vena pulmonar inferior izquierda. Contacta la aorta descendente torácica y el ventrículo izquierdo sin invadirlos claramente. No se observan otras masas o nódulos pulmonares. No hay imágenes de condensación. Trazas enfisema centrolobulillar bilateral de predominio en ambos lóbulos superiores. Leve derrame pleural izquierdo. No se observa derrame pericárdico. Corazón de tamaño normal. Ateromatosis mixta aórtico coronario. Grandes vasos mediastínicos de trayecto y calibre normales. Linfonodos mediastínicos prominentes. No se observan linfonodos mediastínicos mayores de 10 mm de diámetro. Esqueleto torácico sin lesiones traumáticas ni destructivas.

Impresión:
Masa pulmonar basal izquierda de aspecto neoplásic. Leve derrame pleural izquierdo. Trazas enfisema centrolobulillar bilateral. Ateromatosis aórtico coronario mixta.